TC de tórax

Descripción de hallazgos:
Árbol traqueo-bronquial principal permeable. No se observa imágenes de condensación. Trazas de enfisema centroacinar. Nódulos sólidos de 5 mm (imagen 135) y 3 mm (imagen 115) apicales derechos. Nódulo poligonal de 4 mm lingular inferior (imagen 227) sugerente de linfonodo. Superficies pleurales y pericardio sin alteraciones. Corazón de tamaño normal. Calcificaciones coronarias. Grandes vasos mediastínicos de trayecto y calibre normales. Ateromatosis cálcica aórtica y de troncos supraaórticos. No se observan linfonodos mediastínicos aumentados de tamaño. Nódulo tiroideo hipodenso para ístmico derecho de 7 mm. Esqueleto torácico sin lesiones de aspecto agresivo. Secuela de fractura clavicular derecha.

Impresión diagnóstica:
Pequeños nódulos apicales derechos, indeterminados. Leve enfisema pulmonar. Ateromatosis aortocoronaria y supraaórtica. Pequeño nódulo tiroideo.